Hallazgos:
Tubo de traqueostomía bien posicionado. Engrosamiento de paredes bronquiales en las regiones centrales, más evidentes en las regiones inferiores. Leve condensación subpleural basal posterior bilateral asociado a discreto derrame pleural derecho. Bandas lineales de aspecto atelectásico en la língula. Enfisema pulmonar centrolobulillar y paraseptal mayor en las regiones superiores. No se observan nódulos pulmonares. Grandes vasos de configuración y calibre normal. Ateromatosis aórtica y de arterias coronarias. Corazón aumentado de tamaño. En la región paratraqueal superior derecha y en íntima relación con el lóbulo tiroídeo derecho se observa un nódulo de 2.3 cm. de diámetro, con centro hipodenso que se extiende hacia la región superior del tórax. Linfonodos retrocrurales levemente aumentados de tamaño, de 1.4 y 1.1 cm. No se observan adenopatías en las regiones cervicales inferiores ni axilares. Cambios degenerativos en columna dorsal.

Impresión diagnóstica:
Enfisema pulmonar. Leve condensación subpleural basal posterior bilateral con discreto derrame pleural. Corazón aumentado de tamaño. Ateromatosis aórtica y de arterias coronarias. Nódulo del mediastino superior que impresiona de origen tiroídeo derecho con extensión hacia la región superior del tórax. No es descartable que corresponda a una adenopatía simulando una lesión tiroidea, por lo que se sugiere estudiar en forma dirigida. Linfonodos retrocrurales levemente aumentados de tamaño.